Informe de TC de tórax
Descripción de hallazgos: Vía aérea principal permeable. Enfisema pulmonar paraseptal leve mayor a derecha. Quiste del espacio aéreo en el segmento basal anteromedial del lóbulo inferior izquierdo de 13 mm. Bandas parenquimatosas con algunas bronquiolectasias por tracción en la base pulmonar derecha en. Engrosamientos pleuroparenquimatosos en el lóbulo superior derecho, también asociados a algunas bronquiolectasias por tracción. Nódulos sólidos de 13 mm en el segmento apical del lóbulo superior derecho (60), de 3 y 6 mm en el segmento posterior del LSD (imágenes 58, 125 y 116), de 5 mm en la periferia del segmento superior del LID (imagen 116), de 5 y 7 mm en el segmento apicoposterior del LSI (imágenes 45 y 48) y de 3 y 6 mm en la periferia del segmento superior del LII (imágenes 189, 198, 209) y basal posterior del lóbulo inferior izquierdo (214). Superficies pleurales sin alteraciones. Corazón de tamaño normal. Pericardio sin alteraciones. Ateromatosis coronaria. Grandes vasos mediastínicos de calibre y trayecto conservado. Placas ateromatosas parcialmente calcificadas en aorta y vasos supraaórticos. Adenopatías retrocrurales de hasta 9 mm. No se identifican linfonodos mediastínicos mayores de 10 mm. Leve cantidad líquido en el mediastino visceral rodeando el esófago. Esqueleto torácico sin lesiones óseas agresivas ni infiltrativas.
Impresión: Nódulos pulmonares bilaterales de naturaleza indeterminada. Enfisema pulmonar. Algunos cambios fibróticos pulmonares basales derechos. Ateromatosis coronaria, aórtica y de vasos supraaórticos. Adenopatías retrocrurales.